TOMOGRAFÍA COMPUTADA DE TÓRAX
DESCRIPCIÓN DE HALLAZGOS: Tubo traqueal con extremo distal a 53 mm de la carina. Focos de condensación del lóbulo superior derecho y bi basales de leve menor cuantía. No han aparecido otros focos. Derrame pleural bilateral ha aumentado en ambos lados levemente y se ubica en las regiones basales, con relación parcial con los tubos de drenaje. Tubos de pleurostomía en ambos hemitórax, sin cambios. Superficies pleurales y pericardio sin alteraciones. Neumotórax marginal derecho. Discreta disminución de tamaño de colección mediastínica a la derecha de aorta y arteria pulmonar, midiendo 53 mm de diámetro mayor (anteriormente 60 mm). Corazón sin variación. Se ha definido una colección inferior retroesternal en el mediastino donde se observaba regular cantidad de líquido en el estudio previo, sin embargo no presenta captación de contraste en la periferia ni signos categóricos de compromiso inflamatorio adyacente. Grandes vasos mediastínicos sin cambios. Linfonodos mediastínicos sin cambios significativos. Líneas venosas centrales sin cambios. Sonda enteral avanzada a estómago. No se observan signos de dehiscencia de sutura esternal.
IMPRESIÓN: Neumonía multilobar cavitada levemente menor que en estudio previo. Derrame pleural bilateral, de leve mayor cuantía. Colección mediastínica superior de leve menor volumen. Se ha definido una colección mediastínica inferior en este examen.